Antecedentes clínicos de Tetralogia de Fallot operada, insuficiencia pulmonar libre. Hallazgos. Situs solitus bronquial, visceral y atrial. Adecuada congruencia atrioventricular y ventrículoarterial. VI de morfología y volumen normal. Ventrículo derecho dilatado, con un volumen de fin de diástole normalizado por superficie corporal de 130 ml (48-112). La pared libre del VD mide 4 mm en fin de diástole. Función sistólica biventricular conservada. Aurícula derecha de tamaño normal, de 21 cm². Parche anular en tracto salida ventricular derecho - arteria pulmonar, con diámetro mínimo de 30 x 24 mm y máximo de 44 x 36 mm. Parche de cierre de CIV parcialmente calcificado. No se identifica defectos residuales en el tabique interventricular. Arteria pulmonar principal de 19 mm. Dilatación asimétrica de las arterias pulmonares, mayor a izquierda, con diámetro máximo izquierdo previo a la bifurcación de 28 x 30 mm y de 19 x 22 mm a derecha. En el origen, la arteria pulmonar derecha mide 16 x 18 mm y la arteria pulmonar izquierda 21 x 16 mm. Raíz aórtica de calibre normal, y sus medidas en tres cámaras el índice de la sonda siguiente: plano valvular 23 mm, región sinusal 29 mm, unión sinotubular 26 mm, aorta ascendente 29 mm. Origen de la arteria CD normal en el seno de Valsalva derecho, la arteria coronaria izquierda nace de la unión sinotubular izquierda. La distancia mínima entre el tercio medio de la arteria DA y el tracto de salida del VD es de 5 mm. Arco aórtico derecho, con origen especular del tronco vasculares supraaórticos, que se encuentran de calibre normal. Venas pulmonares y sistémicas sin alteraciones. Tráquea y bronquios de calibre normal, permeables. No se identifica áreas de condensación ni lesiones nodulares pulmonares. Pequeña fístula arteriovenosa intrapulmonar en el segmento basal posterior del lóbulo inferior derecho, con aferente de rama de arteria pulmonar de 2 mm y eferente también de 2 mm vena pulmonar inferior. No se identifica adenopatías en mediastino. Cerclajes esternales continuos. No se identifica lesiones óseas. Estrecho contacto entre la tabla interna del cuerpo del esternón y el pericardio.

Impresión diagnóstica:
Dilatación asimétrica de arterias pulmonares, de predominio izquierdo y leve dilatación del tracto de salida del VD. Dilatación ventricular derecha. Arco aórtico derecho.